TOMOGRAFÍA COMPUTADA DE TÓRAX
HALLAZGOS: Se logra adecuado contraste a nivel de arteria pulmonar y ramas segmentarias. No se observan defectos de llene sugerentes de trombos. Arteria pulmonar a nivel de la bifurcación de calibre normal, mide 25 mm. Cámaras cardiacas de tamaño normal, con relación VD/VI menor a 1. Árbol tráqueo-bronquial principal permeable. Esófago distal con contenido denso, que impresiona corresponder a contenido alimentario. Grandes vasos mediastínicos de trayecto y calibre normal. Pulmones sin imágenes de condensación ni nódulos. No se observa derrame pleural. No se observa linfonodos mediastínicos aumentados de tamaño. Esqueleto óseo con cambios degenerativos multisegmentarios.
IMPRESIÓN: Examen negativo para tromboembolismo pulmonar.